TC de tórax

Hallazgos:
Traquea y bronquios principales permeables. Signos de una lobectomía inferior derecha, sin evidencias de proliferación tisular en torno al muñón. Lámina de derrame en espacio post neumonectomía basal derecho. No se evidencia adenopatías mediastínicas, hiliares ni supraclaviculares. Corazón, grandes vasos mediastínicos sin hallazgos significativos. Reservorio de quimioterapia en pared torácica superior izquierda, con extremo distal de catéter en vena cava superior. Pulmones parcialmente insuflados, sin masas o nódulos sospechosos. En el cuerpo vertebral T2 hay una lesión esclerótica que podría corresponder a hemangioma, sin cambios respecto a estudio previo. Aumento de tamaño del tiroides.

Impresión diagnóstica:
Sin evidencia de diseminación o recidiva local de primario conocido. Bocio.